TC de tórax
Hallazgos: Traquea y bronquios permeables de calibre normal. Parénquima pulmonar de estructura conservada, sin focos de condensación ni nódulos sospechosos. Superficies pleurales normales. Corazón y grandes vasos sin cambios. Linfonodos hiliares y mediastínicos de tamaño normal.
Impresión diagnóstica: Examen sin hallazgos sugerentes de diseminación secundaria en el tórax.